TC de tórax

Descripción de hallazgos:
Se logra adecuada opacificacion de arteria pulmonar y de ramas principales, no identificando defectos de llene sugerentes de trombos. El tronco de la arteria pulmonar mide 26 mm. La relación VD/VI es menor a 1. Árbol tráqueo-bronquial principal permeable. Grandes vasos mediastínicos de trayecto y calibre normal. Condensación de base periférica en segmento posterior del LSD y en segmentos basales de ambos lóbulos inferiores. Moderado derrame pleural bibasal. No se observa linfonodos mediastínicos aumentados de tamaño. Corazón de tamaño normal.

Impresión diagnóstica:
Examen sin signos de tromboembolismo pulmonar. Condensaciones bibasales y en LSD. Moderado derrame pleural bibasal.